INFORME DE TC DE TÓRAX
HALLAZGOS: Árbol traqueo-bronquial principal permeable. Pequeña dilatación bronquial aislada en el lóbulo inferior derecho. Pulmones adecuadamente insuflados, No se observan imágenes de condensación. No se observan nódulos mayores de 3 mm. Pequeños granulomas calcificados. Superficies pleurales y pericardio sin alteraciones. Corazón de tamaño normal, pericardio fino. Grandes vasos mediastínicos de trayecto y calibre normales. No se observan linfonodos mediastínicos aumentados de tamaño. Esqueleto torácico sin lesiones traumáticas ni infiltrativas. Cuerpos extraños metálicos en la región escapular derecha.
IMPRESIÓN: Examen sin hallazgos significativos.